Informe de TC de tórax

Descripción de hallazgos:
Árbol traqueobronquial principal permeable. Ascenso diafragmático izquierdo. No se observan focos de condensación. Nódulo pulmonar sólido, poligonal, de 4 mm, adyacente a la cisura mayor derecha (imagen 175) con aspecto de linfonodo. No se identifican nódulos sospechosos. Retículo subpleural de predominio en las regiones posteriores, con gradiente ápico-basal, acompañado de bronquiectasias y bronquiolectasias por tracción bilaterales y vidrio esmerilado peribroncovascular medio- basal. No se observa panalización. Leve enfisema paraseptal. Superficies pleurales y pericardio sin alteraciones. Aumento de tamaño de la aurícula izquierda. El resto de cavidades cardíacas son de tamaño normal. Grandes vasos mediastínicos de trayecto normal. Dilatación del tronco de la arteria pulmonar, mide 32 mm. Ateromatosis calcificada aórtica, de arterias carótida común y subclavia izquierdas. Calcificaciones coronarias. Algunos linfonodos mediastínicos calcificados. No se identifican adenopatías hiliares o mediastínicas. Fractura con signos de consolidación avanzada de la 5ta costilla derecha. Esqueleto torácico visible sin lesiones de aspecto agresivo.

Impresión diagnóstica:
Enfermedad pulmonar intersticial fibrosante, con patrón no consistente con neumonía intersticial usual, pudiera corresponder a una NSIP fibrosa. El vidrio esmerilado pudiera ser manifestación de enfermedad pulmonar intersticial o ser residual de neumonía viral, según antecedentes. Dilatación del tronco de la arteria pulmonar y de la aurícula izquierda. Leve enfisema pulmonar. Ateromatosis aórtica, coronaria y troncos supraaórticos.